TC DE TÓRAX

HALLAZGOS:
Árbol traqueo-bronquial principal permeable. Pulmones adecuadamente insuflados, sin imágenes de condensación ni nódulos. Fina banda atelect{asica subsegmentaria basal posterior derecha. Superficies pleurales y pericardio sin alteraciones. Corazón de tamaño normal. Grandes vasos mediastínicos de trayecto y calibre normales. No se observan linfonodos mediastínicos aumentados de tamaño. Pequeño hemangioma del cuerpo vertebral T5. Resto del esqueleto torácico sin lesiones. Incidentalmente se aprecian cálculos en vesícula biliar.

IMPRESIÓN:
Fina banda atelectásca subsegmentaria basal posterior derecha. Colelitiasis.